INFORME DE TC DE TÓRAX

DESCRIPCIÓN DE HALLAZGOS:
Árbol traqueo bronquial principal permeable. No se identifican imágenes de condensación. Se identifica aumento de la atenuación de tipo vidrio esmerilado, asociado a leve retículo en región subpleural en los lóbulos inferiores, que se revierte al adquirir en prono. Atelectasias subsegmentarias bibasales, sin cambios. Nódulo calcificado de 6 mm (imagen 135) en el segmento superior del lóbulo inferior derecho y linfonodo prevascular de 5 mm (imagen 82), sin cambios significativos con respecto a estudio previo. Dilatación del tronco de arteria pulmonar a 37 mm. Cardiomegalia global. Calcificación moderada de las arterias coronarias. Superficies pleurales y pericardio sin alteraciones. Resto de estudio sin cambios.

IMPRESIÓN DIAGNÓSTICA:
Signos de hipertensión pulmonar. Cardiomegalia, ateromatosis coronaria.